Tomografía computada de tórax

Antecedentes: Neumonía por COVID. Persiste cansancio y dificultad respiratoria leve. Se compara con tomografía del 2-7-20 Hallazgos Árbol traqueo bronquial principal Significativa disminución de densidad de opacidades en vidrio esmerilado, que persisten con similar distribución. Escaso refuerzo interlobulillar en la periferia de língula, lóbulo medio y ambos lóbulos inferiores. No se observan focos de condensación ni dilatación de la pequeña vía aérea. No se observan nódulos sospechosos Ascenso diafragmático derecho Superficies pleurales y mediastínicas sin alteraciones, se ha resuelto el neumomediastino. Corazón de tamaño normal Grandes vasos mediastínicos de trayectos y calibres normales. No se observan linfonodos hiliares o mediastínicos aumentados de tamaño No se observan lesiones óseas traumáticas ni destructivas.

Impresión diagnóstica:
Disminución del compromiso pulmonar bilateral Neumomediastino resuelto.